Tomografía computada de tórax
Hallazgos: Árbol tráqueo-bronquial principal permeable. Atelectasia de aspecto cicatricial y bronquiectasias varicosas en el segmento posterior y apical del lóbulo superior derecho, con desplazamiento del mediastino hacia el mismo lado. No se observa nódulos ni imágenes de condensación. Grandes vasos mediastínicos de trayecto y calibre normal. La arteria pulmonar mide 22 mm, la aorta ascendente 33 mm y la aorta descendente 24 mm. No se observa derrame pleural. Placas calcificadas en la pleura diafragmática y parietal bilateral, de predomino a derecha. Linfonodos mediastínicos menores de 10 mm. Corazón de tamaño normal, sin derrame pericárdico. Leve dilatación del esófago proximal, sin engrosamiento parietal.
Impresión diagnóstica: Atelectasia cicatricial y bronquiectasias en el lóbulo superior derecho. Signos de enfermedad pleural relacionada al asbesto.